TC de tórax
Hallazgos: Aorta torácica y troncos supraaórticos de disposición y calibre conservados, presenta algunas placas ateromatosas parcialmente calcificadas que no producen estenosis significativa. No se identifican flap de disección, hematomas ni aneurismas. No se observa cambios inflamatorios perivasculares. Tronco de arteria pulmonar de calibre normal, mide 27 mm. Árbol traqueo-bronquial principal permeable. Bronquiectasias por tracción bilaterales, mayor hacia las bases, que se asocian a opacidades reticulares y en vidrio esmerilado de predominio basal y periférico. No se identifican focos de condensación, derrame pleural ni nódulos sospechosos. No se observa panalización. Quiste pulmonar aislado de 7 mm en el lóbulo medio. No se evidencia derrame pleural, derrame pericárdico laminar. Corazón de tamaño normal. Calcificación del anillo mitral. Grandes vasos mediastínicos de trayecto y calibre normales. Arterias bronquiales prominentes. No se observan linfonodos mediastínicos aumentados de tamaño. Linfonodo cervical inferior derecho e hiliar derecho de 10 mm. Esqueleto torácico sin lesiones.
Impresión: Estudio angiográfico de aorta sin hallazgos patológicos. Leve ateromatosis aórtica, coronaria y de troncos supraaórticos. Enfermedad pulmonar difusa con fibrosis, con patrón de posible UIP.